TC de tórax
Descripción de hallazgos: Se logra adecuado contraste a nivel de arteria pulmonar y ramas segmentarias. Defecto de llenado correspondiente a trombos en arterias para lóbulos superior e inferior y para segmentos basales del pulmón derecho. Arteria pulmonar a nivel de la bifurcación de calibre normal, mide 27 mm Cámaras cardiacas de tamaño normal, sin desviación de septo y con relación VD/VI menor a 1. Árbol tráqueo-bronquial principal permeable. Grandes vasos mediastínicos de trayecto y calibre normal. Pulmones bien insuflados, sin imágenes de condensación ni nódulos. No se observa derrame pleural. Escasos linfonodos paratraqueales inferior derecho de hasta 10mm.
Impresión: TEP de arterias lobares superior e inferior derechas y de arterias segmentarias basales derechas. NOTA : Se da aviso de inmediato vía telefónica a enfermera residente del Servicio de Cirugía.